TC DE TÓRAX
DESCRIPCIÓN DE HALLAZGOS: Adecuado contraste de la arteria pulmonar y sus ramas principales. No se observa defectos de llene sugerentes de trombos. El tronco de la arteria pulmonar persiste aumentado de calibre, sin cambios. Corazón globalmente aumentado de tamaño, especialmente a expensas de las cavidades derechas. Persiste derrame pericárdico moderado con engrosamiento del pericardio. Restantes estructuras mediastínicas y campos pulmonares sin cambios.
IMPRESIÓN: Examen sin evidencias de tromboembolía pulmonar. Examen sin cambios.